Informe de TC de tórax

Descripción de hallazgos:
Árbol traqueo-bronquial principal permeable. Divertículo traqueal superior a derecha. Moderado enfisema con una paraseptal y centrolobulillar. Adyacente a las áreas de enfisema, especialmente en los lóbulos inferiores y hacia la periferia pulmonar se observa tenue vidrio esmerilado. Algunos pequeños nódulos pulmonares bilaterales, el de mayor tamaño de 5 mm en el segmento basal posterior del LII (imagen 205/299). No se observa imágenes de condensación ni neumotórax. Superficies pleurales y pericardio sin alteraciones. Corazón de tamaño normal. Grandes vasos mediastínicos de trayecto y calibre normales. Placas de ateromas calcificadas en arterias coronarias. Algunos linfonodos mediastínicos de hasta 10 mm. Esqueleto torácico sin lesiones traumáticas ni infiltrativas. Nódulo tiroideo izquierdo posterior de aproximadamente 13 mm.

Impresión:
Moderado enfisema pulmonar. El vidrio esmerilado asociado puede traducir neumonía intersticial descamativa. Pequeños nódulos pulmonares bilaterales, de naturaleza indeterminada. Ateromatosis coronaria. Nódulo tiroideo izquierdo.